TC de tórax
Hallazgos: Tráquea y bronquios principales permeables. La tráquea presenta estenosis que se extiende desde inmediatamente caudal a la glándula tiroides hasta el nivel del arco aórtico, en extensión craneocaudal aproximadamente 3.7 cm. Defecto de la pared posterior de la tráquea torácica proximal, este efecto determina una cavidad de contenido aéreo hacia posterolateral derecho de la tráquea, con una profundidad de aproximadamente 12 mm. Bronquios principales permeables. Parénquima pulmonar hipo insuflados, atelectasia del lóbulo inferior izquierdo con bronquios permeables, cicatriz retráctil parcialmente calcificada de ambos vértices pulmonares mayor a derecha. Nódulo densamente calcificado en el segmento lateral del lóbulo medio. Quistes agrupados en el segmento basal medial del lóbulo inferior derecho, algunos con engrosamiento parietal y contenido líquido el cual ha disminuido respecto estudio previo. Ganglios calcificados en los hilios pulmonares. No observo adenopatías hiliares ni mediastínicas. Corazón de tamaño global conservado, grandes vasos del mediastino de calibre y configuración habitual, ateromatosis cálcica del arco y los troncos supraaórticos. Arteria pulmonar de calibre normal, no observo imagen de tromboembolismo. Cavidad residual de paredes engrosadas, con leve cantidad de líquido y gas en el seno costofrénico posterior izquierdo. En mediastino se observa cambios por esofagectomía, no se observan colecciones. Cambios postquirúrgicos de la pared torácica con elementos de osteosíntesis de alambre, fracturas costales en consolidación bilaterales. Escasa representación filiforme de la vena subclavia derecha, con circulación colateral por la pared torácica derecha. Enfisema las partes blandas paratraqueales izquierdas y región anterior del cuello.
Impresión: Defecto de la pared posterior de la tráquea, con una cavidad localizada retrotraqueal secundaria. Enfisema en partes blandas cervicales inferiores. Fracturas costales múltiples bilaterales en consolidación parcial. Leves cambios por trombosis antigua de la vena subclavia derecha con circulación colateral. Ateromatosis aórtica. Resto sin cambios.